TC de tórax
Descripción de hallazgos: Examen técnicamente adecuado, con buena opacificación de la arteria pulmonar y sus ramas. No se observan defectos de llene en el árbol arterial pulmonar compatibles con trombos. Tronco de la arteria pulmonar de 21 mm de diámetro. Cámaras cardiacas de tamaño conservado, con relación VD/VI < 1. Grandes vasos mediastínicos sin alteraciones. prominencia de la arteria bronquiales. Árbol traqueo-bronquial principal permeable. Pulmones adecuadamente insuflados. Se observan áreas parcheadas de atenuación en vidrio esmerilado, de distribución difusa, con algunas áreas en mosaico. Focos de relleno alveolar de distribución periférica en lóbulos superiores y lóbulo medio. Superficies pleurales y pericardio sin alteraciones. Adenopatías mediastínicas paratraqueales y subaórticas de hasta 10 mm en su eje menor, Esqueleto torácico sin lesiones traumáticas ni infiltrativas evidentes.
Impresión: Examen sin evidencias de tromboembolismo pulmonar. Focos de relleno alveolar periféricos, que pueden estar en contexto de cuadro inflamatorio-infeccioso. Los hallazgos descritos a nivel pulmonar pueden reflejar enfermedad de la vía aérea pequeña. Adenopatías mediastínicas, inespecificas.